Tomografía computada de tórax

Hallazgos:
Examen técnicamente limitado por artefactos de movimiento respiratorio. Árbol traqueo-bronquial principal permeable. Pulmones sin imágenes de condensación ni nódulos sospechosos. Superficies pleurales y pericardio sin alteraciones. Corazón aumentado de tamaño. Ateromatosis coronaria. Marcapaso sobreproyectado en región pectoral izquierdo con electrodos continuos en aurícula y ventrículo derecho. Grandes vasos mediastínicos de trayecto y calibre normales. Ateromatosis cálcica en arco aórtico, aorta descendente y vasos supraaórticos. No se observan linfonodos mediastínicos aumentados de tamaño. Esqueleto torácico sin lesiones infiltrativas.

Impresión:
Cardiomegalia. Ateromatosis aórtica, coronaria y troncos supraaórticos.